TOMOGRAFÍA COMPUTADA DE TÓRAX
DESCRIPCIÓN DE HALLAZGOS: Árbol tráqueo-bronquial principal permeable. Secreciones traqueales. Grandes vasos mediastínicos de trayecto y calibre normal. La aorta ascendente mide 29 mm y la descendente 24 mm. El tronco de la arteria pulmonar principal mide 20 mm. Leve dilatación de arterias bronquiales. Retorno venoso pulmonar y sistémico normal. Enfisema buloso bilateral con bulas de gran tamaño (hasta 18 mm) que comprimen el parénquima pulmonar adyacentes, en mayor medida los lóbulos superiores y el lóbulo medio. Se asocian a enfisema centroacinar y paraseptal, de predominio en ambos lóbulos superiores. Condensación y atelectasia en el segmento posterior del lóbulo superior derecho, la língula y segmento posterior del lóbulo inferior derecho. No se observa neumotórax. No se observa linfonodos mediastínicos aumentados de tamaño. Corazón de tamaño normal.
IMPRESIÓN DIAGNÓSTICA: Extenso enfisema buloso bilateral con compresión y atelectasia del parénquima pulmonar.